Tomografía computada de tórax

Hallazgos:
Árbol traqueo-bronquial principal permeable, con engrosamiento difuso de las paredes bronquiales. No se observan imágenes de condensación ni nódulos sospechosos. Finas opacidades reticulares bibasales, que posiblemente están en contexto de hipoinsuflación. No se observa derrame pleural. Pericardio sin alteraciones. Corazón de tamaño normal. Ateromatosis calcificada coronaria. Grandes vasos mediastínicos de calibre y trayecto conservado, con placas ateromatosas complejas, hipodensas de superficie irregular en la aorta descendente. No se identifican linfonodos mediastínicos mayores a 10 mm. No se observan lesiones óseas infiltrativas ni destructivas. Nódulos tiroideos hipodensos bilaterales.

Impresión:
Examen sin hallazgos sugerentes de una enfermedad neoplásica en el tórax. Ateromatosis aortocoronaria. Nódulos tiroideos bilaterales.